TC DE TÓRAX

HALLAZGOS:
Marcapasos bicameral, con cables indemnes cuyos extremos distales se ubican en ventrículo derecho y aurícula derecha. Estos generan artefactos metálicos lo que disminuye la calidad de la imagen. Aorta con artefactos de movimiento. Sus medidas son las siguientes: Región Medida (mm) Anillo valvular 29 Región sinusal 39 Unión sinotubular 34 Aorta ascendente 40 Cayado aórtico 28 Istmo aórtico 27 Aorta descendente 28 No se observa flap de disección ni hematomas murales. Principales ramas aórticas de calibre y trayecto habitual, permeables. Árbol tráqueo-bronquial principal permeable. Pulmones bien insuflados, sin imágenes de condensación ni nódulos. No se observa derrame pleural. No se observa linfonodos mediastínicos aumentados de tamaño. Corazón de tamaño normal.

IMPRESIÓN:
Leve dilatación de aorta ascendente.